Informe de TC de tórax

Hallazgos:
Tráquea y bronquios principales permeables. No se observan imágenes de condensación. Cambios post actínicos en el lóbulo superior izquierdo. Nódulo pulmonar espiculado en segmento superior del lóbulo inferior izquierdo, de 24 x 25 x 27 mm en sus diámetros transverso, anteroposterior y longitudinal respectivamente. Incontables nódulos pulmonares bilaterales de distribución al azar, el de mayor tamaño de 6 mm en língula (imagen 193). Atelectásicas en bases pulmonares y lóbulo medio Corazón de tamaño normal. Calcificaciones en vasos coronarias y en plano valvular aórtico. Grandes vasos mediastínicos de trayecto y calibre conservados. Placas ateromatosas calcificadas en la arco aórtico, en aorta descendente y en vasos supraaórticos. Elongación de arterias carótidas comunes. Pericardio sin alteraciones. No se observa derrame pleural. No se observan linfonodos mediastínicos mayores de 10 mm. Lesión esclerótica en arco costal anterolateral de la sexta costilla derecha, con leve reacción perióstica. Nódulos tiroideos bilaterales, los de mayor tamaño de hasta 6 mm a izquierda. Mastectomía izquierda. Lesión nodular de 11 mm en el plano celular subcutáneo la región pectoral izquierda, de aspecto indeterminado.

Impresión:
Nódulo pulmonar espiculado izquierdo, de aspecto neoplásico. Puede corresponder a un primario pulmonar. Numerosos nódulos pulmonares bilaterales, de aspecto metastásico. Lesión esclerótica en 6º arco costal derecho, de aspecto indeterminado. Considerar implante secundario. Ateromatosis aorta coronaria y de vasos supraaórticos Nódulos tiroideos bilaterales.